Tomografía computada de tórax

Hallazgos:
Tráquea y bronquios principales permeables, de calibre conservado. Parénquima pulmonar sin imágenes de condensación, ni nódulos sospechosos. Superficie pleural sin alteraciones. Grandes vasos mediastínicos de calibre y trayecto conservado. Corazón de tamaño normal. No se observa derrame pericárdico. No se identifican linfonodos mediastínicos mayores a 10 mm de diámetro menor. Escoliosis de la columna dorsal alta de convexidad izquierda. Esqueleto óseo torácico sin lesiones destructivas.

Impresión:
Examen sin evidencias de diseminación intratorácica de su primario conocido.